TC de tórax

Hallazgos:
Derrame pleural izquierdo tabicado de moderada cuantía. Las hojas pleurales también se observan engrosadas y realzan con el medio de contraste. Condensación periferia en el lóbulo inferior izquierdo, posiblemente por atelectasia pasiva secundaria al derrame. En el lóbulo inferior derecho se observa algunas densidades tenues intralobulillares que podrían corresponder a focos infecciosos. El árbol traqueo bronquial principal se observa permeable. Calcificaciones en arterias coronarias.

Impresión:
Derrame pleural izquierdo tabicado.